TC DE TÓRAX
HALLAZGOS: Árbol traqueo-bronquial principal permeable. Han disminuido significativamente de tamaño los focos de condensación del lóbulo superior derecho, lóbulo medio y língula. Actualmente se observa tenue vidrio esmerilado en el segmento posterior del lóbulo superior, una banda atelectásica y leve condensación en el lóbulo medio y atelectasia en el segmento lingular inferior con leve dilatación bronquial. No han aparecido otros focos de relleno alveolar. Leve vidrio esmerilado peribronquial en el lóbulo medio. No se observan nódulos sospechosos. Superficies pleurales sin engrosamientos o derrame. Corazón de tamaño normal. Grandes vasos mediastínicos de trayecto y calibre normales. No se observan linfonodos mediastínicos aumentados de tamaño. Leve espondilosis multisegmentaria cervicotorácica.
IMPRESIÓN: Resolución parcial, casi completa de los focos de condensación visualizados en estudio previo. Atelectasia del segmento lingular inferior